Informe de TC de tórax

Antecedentes clínicos:
Obs tromboembolismo pulmonar.

Hallazgos:
Defectos de llene segmentarios en todos los lóbulos compatibles con trombos. El tronco de la arteria pulmonar de calibre normal, mide 25 mm. Defectos de perfusión segmentarios en el mapa de yodo. Corazón de tamaño normal, sin signos sobrecarga derecha. Aterosclerosis aórtica y coronaria. Linfonodos mediastínicos e hiliares de tamaño normal. En el parénquima pulmonar no se observan focos de condensación. Banda atelectásica basales bilaterales. Mínima cantidad líquido pleural bilateral. Estructura ósea sin lesiones.

Impresión:
Examen compatible con tromboembolismo pulmonar sin signos de sobrecarga derecha. Mínimo derrame bilateral. Aterosclerosis aórtica y coronaria.